TC de tórax
Hallazgos: Tráquea y bronquio principal izquierdo con secreciones. No se identifica condensación ni nódulos pulmonares. En la periferia del segmento basal lateral derecho se identifica nódulo en vidrio esmerilado de 5 mm , en LII otro nódulo en vidrio esmerilado de 7 mm. No se visualiza derrame pleural. Corazón de tamaño normal. Pericardio sin alteraciones. Grandes vasos mediastínicos de calibre conservado. El tronco de la arteria pulmonar mide 21 mm. Vía venosa yugular izquierdo con extremo en vena cava superior. No se identifica linfonodo mediastínico aumentado de tamaño. Tejido tímico de aspecto conservado. No se identifica lesiones óseas destructivas. Signos tomograficos de anemia.
Impresión: Pequeños nódulos pulmonares subsolidos, inespecíficos.